Informe de TC de tórax
Descripción de hallazgos: Árbol traqueo-bronquial principal permeable. Engrosamiento bronquial bilateral. Pulmones adecuadamente insuflados, sin imágenes de condensación. Nódulo calcificado de 4 mm en lóbulo inferior derecho. Superficies pleurales y pericardio sin alteraciones. Corazón de tamaño normal. Aorta y arteria pulmonar de calibre conservado. Drenaje del lóbulo superior izquierdo al tronco venoso braquiocefálico. No se observan linfonodos mediastínicos aumentados de tamaño. Esqueleto torácico sin lesiones traumáticas ni infiltrativas evidentes.
Impresión: Leves signos inflamatorios bronquiales Drenaje venoso pulmonar anómalo del lóbulo superior izquierdo.